TOMOGRAFÍA COMPUTADA DE TÓRAX

HALLAZGOS:
Examen técnicamente adecuado, con buena opacificación de la arteria pulmonar y sus ramas. No se observan defectos de llene en el árbol arterial pulmonar compatibles con trombos. Tronco de la arteria pulmonar de 30 mm de diámetro. Aumento del tamaño cardiaco, con relación VD/VI < 1. Placas de ateroma calcificadas en arco aórtico y vasos supraaórticos, la mayor en la arteria subclavia izquierda con una estenosis cercana a un 50%. Algunos linfonodos mediastínicos paraaórticos, el mayor de 10 mm. Superficies pleurales y pericardio sin alteraciones. Árbol traqueo-bronquial principal permeable. Pulmones poco insuflados, con engrosamiento del intersticio axial y periférico, y opacidades en vidrio esmerilado de predominio central como signos de congestión pulmonar. Derrame pleural bilateral leve-moderado con atelectasias pasivas subsegmentarias bibasales. No se observan imágenes de condensación ni nódulos mayores de 3mm. Esqueleto torácico sin lesiones traumáticas ni infiltrativas evidentes. Catéter venoso subclavio derecha con extremo distal en aurícula derecha.

IMPRESIÓN DIAGNÓSTICA:
Examen sin evidencias de tromboembolismo pulmonar. Signos de congestión pulmonar. Aumento del calibre de la arteria pulmonar, hallazgo que puede estar en contexto de hipertensión pulmonar. Derrame pleura bilateral con Atelectasias pasivas bibasales. Cardiomegalia.